Informe de TC de tórax

Descripción de hallazgos:
Vía aérea principal permeable. Escaso material con densidad de tejido de partes blandas en el lumen traqueal, que podrían corresponder a secreciones mucosas. No se observan focos de condensación pulmonares ni nódulos sospechosos. No se observa derrame pleural ni neumotórax. Corazón de tamaño normal. Calcificaciones de las arterias coronarias. No se observa derrame pericárdico. Grandes vasos mediastínicos de trayecto y calibre normal. Placas de ateroma calcificadas del arco aórtico y aorta descendente. No se observan linfonodos mayores de 10 mm. Esqueleto torácico sin lesiones traumáticas ni destructivas. Cambios degenerativos de la columna dorsal.

Impresión:
Ateromatosis aortocoronaria.